TOMOGRAFÍA COMPUTADA DE TÓRAX

HALLAZGOS:
Árbol tráqueo bronquial principal permeable. Leve engrosamiento bronquial bilateral. Opacidad focal en vidrio esmerilado en el segmento posterior del LSD y algunas opacidades en vidrio esmerilado peribronquiales bilaterales más evidentes en el LSD. Grandes vasos mediastínicos de calibre y trayecto normal. Aterosclerosis aórtica y coronaria. Nódulo sólido de 3 mm en el segmento superior de LII (imagen 95). Nódulo 3 mm en el lóbulo superior derecho (imagen 73). No se observa derrame pleural. No se identifican adenopatías mediastínicas. Algunos linfonodos calcificados subcarinales e hiliares izquierdos. Silueta cardíaca de tamaño normal. No se observan lesiones óseas torácicas destructivas.

IMPRESIÓN DIAGNÓSTICA:
La opacidades pulmonares en vidrio esmerilado descritas son compatibles con cambios inflamatorios. Pequeños nódulos pulmonares de naturaleza indeterminada.